TOMOGRAFÍA COMPUTADA DE TÓRAX
HALLAZGOS: Vía aérea principal permeable. No se observa focos de condensación ni nódulos sospechosos. Superficies pleurales lisas. No se observa derrame pleural. Grandes vasos del mediastino de calibre normal, permeables. Placas de ateroma hipodensas aórticas. Linfonodos mediastínicos de tamaño normal. Esqueleto torácico sin lesiones infiltrativas. Fracturas de quinto y sexto arcos costales anteriores izquierdos con signos de consolidación en evolución y fracturas de aspecto antiguo de sexto y séptimo arcos costales anteriores derechos. Pequeñas costillas cervicales bilaterales, como variante anatómica.
IMPRESIÓN: Ateromatosis aórtica. Fracturas costales.